TC de tórax

Descripción de hallazgos:
Aorta torácica de calibre y trayecto conservado en todos sus segmentos. No se observan imágenes de disección, trombo mural, dilatación aneurismática ni ulcera penetrante. Tronco de la arteria pulmonar de calibre normal. No se observan defectos de llene en las ramas de la arteria pulmonar. Corazón de tamaño normal. Linfonodos mediastínicos de tamaño normal. Superficies pleurales y pericardio sin alteraciones. Árbol traqueo-bronquial principal permeable. Pulmones adecuadamente insuflados, sin imágenes de nódulos. Imágenes de árbol en brote y vidrio esmerilado en el segmento anterior del lóbulo superior derecho. Bandas atelectásicas bibasales. Esqueleto torácico sin lesiones. En cortes abdominales se observa lesión nodular de 14mm en suprarrenal izquierda con una densidad de 10 UH en sin contraste y adenopatía de 10mm en el ligamento gastro-hepático.

Impresión:
Los cambios descritos en el lóbulo superior derecho pudiesen estar en contexto de cuadro inflamatorio agudo en evolución. Adenoma suprarrenal izquierdo. Adenopatía en el ligamento gastrohepático. Se sugiere estudio endoscópico.